Tomografía computada de tórax
Hallazgos: Árbol traqueo-bronquial principal permeable. Pulmones adecuadamente insuflados, sin imágenes de condensación ni nódulos. Discreto patrón reticular en segmentos basales posteriores, probablemente por hipoventilación a ese nivel. No se observa derrame pleural, pericárdico ni neumotórax. Corazón de tamaño normal. Grandes vasos mediastínicos de trayecto y calibre normales. No se observan linfonodos mediastínicos mayores de 10 mm. Fractura no desplazada del cuerpo vertebral del T11, de curso oblicuo desde el tercio posterior de la plataforma superior, hacia inferior y anterior.
Impresión diagnóstica: Fractura no desplazada de las columna anterior y media del cuerpo vertebral de T11.